Hallazgos: Artefacto de movimiento respiratorio, limitando el estudio actual. Vía aérea principal permeable, con obstrucción parcial de ambos bronquios lobares inferiores. Atelectasia total de lóbulo inferior izquierdo y parcial del resto de los lóbulos pulmonares. No se observa imágenes categóricas de condensación. Leve derrame pleural izquierdo. Corazón de tamaño normal. Grandes vasos mediastínicos de calibre normal. No se observa linfonodos aumentados de tamaño. Alteración morfológica de la pared torácica, con severa incurvación escoliótica de la columna dorsolumbar. Esqueleto torácico sin lesiones infiltrativas evidentes.